TC de tórax

Hallazgos:
Árbol traqueo-bronquial principal permeable. No se observa imágenes de condensación ni nódulos mayores a 4 mm. Superficies pleurales y pericardio sin alteraciones. Corazón de tamaño normal. Grandes vasos mediastínicos de trayecto y calibre normales. No se observa linfonodos mediastínicos aumentados de tamaño. Esqueleto torácico sin lesiones destructivas. El índice de Haller es de 2.5, medido a nivel de la apófisis xifoides. Tilt esternal hacia la izquierda, con un ángulo de aproximadamente 13° respecto del plano horizontal.

Impresión diagnóstica:
Examen sin hallazgos patológicos.